Hallazgos: Árbol traqueo-bronquial principal permeable. Densidades reticulares y en vidrio esmerilado parchadas de distribución central y periférica en ambos pulmones, asociado a algunas bronquilectasias por tracción. El compromiso es similar en lobulos superiores e inferiores. No se observa panal. Nódulo de 9 mm en LII (imagen 151), difusamente calcificado, de aspecto benigno. Corazón de tamaño normal. Grandes vasos mediastínicos de trayecto y calibre normales. No se observan adenopatías mediastínicas. Linfonodo mediastínico calcificado subcarinal, linfonodo de 10mm en su eje corto paratraqueal inferior derecho. Quiste renal simple derecho de 26mm en polo renal superior.
Impresión: Enfermedad pulmonar difusa fibrosante con patrón no consistente con UIP. Considerar en el diagnóstico diferencial Neumonitis por hipersensibilidad, compromiso pulmonar asociado a enfermedad del tejido conectivo, toxicidad a drogas. Nódulo pulmonar calcificado de aspecto benigno en el lóbulo inferior izquierdo.